Informe de TC de tórax
Hallazgos: Tubo endotraqueal permeable localizado a 15 cm de la carina. Leve engrosamiento bronquial. Parénquima pulmonar con densidades reticulares intralobulillares corticales bilaterales, de leve predominio superior, con bronquiolectasias por tracción. Fenómenos de atelectasia periferica en los lóbulos inferiores, posiblemente por fenómenos hipoventilatorios. Quiste pulmonar apical izquierdo. Algunas calcificaciones nodulares de hiliares derechas y subcarinales, sugerentes de adenopatías calcificadas. No se observan linfonodos mediastínicos aumentado de tamaño. Corazón de tamaño normal. Pericardio sin alteraciones. Grandes vasos mediastínicos de trayecto y calibre normales. Ateromatosis calcificada de aorta y sus ramas supraaorticas y coronarias. Pequeño engrosamiento pleural plano en relación al aspecto posterior de la cisura menor. Esqueleto torácico sin lesiones de aspecto destructivo.
Impresión diagnóstica: Enfermedad pulmonar difusa fibrosante, patron posible UIP Hipoinsuflacion y atelectasias bibasales. Ateromatosis calcificada aortocoronaria.